TC de tórax
Hallazgos: Árbol traqueo-bronquial principal permeable. Bronquiolectasia aislada en segmento apical del LSD Destaca la presencia de micronódulos perilinfáticos de predominio en lóbulos inferiores, mayor a izquierda y en segmento posterior del lóbulo superior derecho. Superficies pleurales y pericardio sin alteraciones. No se observan focos de condensación ni nódulos de carácter sospechoso. Corazón de tamaño normal. Grandes vasos mediastínicos de calibre y trayecto conservado. Adenopatía paratraqueal baja derecha de 14 mm y subaórtica de 11 mm. Esqueleto torácico sin lesiones traumáticas ni infiltrativas evidentes. Cambios degenerativos en columna dorsolumbar. Signos de daño hepático crónico.
Impresión: Patrón micronodular perilinfático de predominio en lóbulos inferiores, entre los diagnósticos diferenciales considerar enfermedad granulomatosa del tipo sarcoidosis. Adenopatías mediastínicas.